Informe de TC de tórax
Antecedentes: SIRS en estudio.
Descripción de hallazgos: Tráquea y bronquios permeables. Extensa placa pleural y engrosamiento pleural derecho calcificado (fibrotórax) que retrae el hemitórax. Adyacente a este se observa parénquima pulmonar atelectásico y en la región superior una colección líquida de 38 mm de diámetro rodeada por condensación pulmonar. Esta colección se observa mejor definida que en el estudio previo y de leve mayor tamaño. Además se observan otras opacidades hipodensas en el espesor de la atelectasia-condensación pulmonar periférica derecha descrita. En el resto del parénquima pulmonar derecho se observa en enfisema y alguna bandas atelectásicas subsegmentarias. Pulmón izquierdo con bandas atelectásicas subsegmentarias, derrame pleural marginal izquierdo y atelectasia en segmento basal posterior y subsegmento medial. Aorta torácica y arteria pulmonar sin cambios. Corazón también sin variaciones. Aterosclerosis aórtica y coronaria con placas complejas en el cayado aórtico. Adenopatías hiliares derechas de hasta 14 mm, posiblemente reactivas. Estructura ósea sin lesiones destructivas o infiltrativas.
Impresión: Fibrotórax derecho. Colección adyacente a la imagen del fibrotórax, que impresiona corresponder a una colección intraparenquimatosa asociada a condensación pulmonar, cuyo origen más probable es un proceso infeccioso. Adenopatías hiliares derechas reactivas. Enfisema pulmonar. Atelectasias en el pulmón izquierdo. Aterosclerosis aórtica y coronaria.